TC de tórax

Descripción de hallazgos:
Se compara con TAC previo del 03 de Diciembre del 2009. Los pequeños nódulos pulmonares del segmento apical del lóbulo superior derecho y segmento anterior del lóbulo superior izquierdo no presentan variaciones. No han aparecido otros nódulos pulmonares. Fina imagen lineal de aspecto residual en el lóbulo medio. No se observa derrame pleural. Árbol traqueo bronquial principal permeable. Placas calcificadas en las paredes aórticas y algunas de sus ramas. Calcificaciones en arterias coronarias.

Impresión:
Ateromatosis cálcica aórtica y coronaria. Nódulos pulmonares bilaterales sin cambios significativos con respecto a Tomografía previa. Bocio multinodular.